TC de tórax

Hallazgos:
Válvula aórtica de morfología tricúspide, con leve dilatación de la región sinusal, que mide hasta 44 mm. Aorta torácica de calibre y trayecto normal, sin flaps de disección, estenosis ni imágenes sugerentes de hematomas intramurales. Medidas aproximadas de la raíz y aorta torácica: Anillo 28 x 24 mm. Porción sinusal: 39 x 44 x 42 mm. Unión seno tubular 35 mm Aorta ascendente máximo 33 mm. Aorta torácica descendente proximal 32 mm Aorta torácica tercio medio 26 mm Aorta a nivel del diafragma. 25 mm. Troncos supra aórticos de configuración habitual y permeables. Origen normal de los vasos coronarios, permeables en sus segmentos proximales. Superficies pleurales y pericardio sin alteraciones. Corazón de tamaño global normal. Leve dilatación de la aurícula derecha. Pequeña adenopatía subaórtica de 10mm. Tronco de la arteria pulmonar de calibre normal, mide 28mm. Vía aérea central principal permeable. Parénquima pulmonar sin imágenes de condensación ni nódulos sospechosos. Esqueleto torácico sin lesiones agresivas evidentes.

Impresión:
Dilatación de la raíz aórtica. Aorta torácica de calibre normal.